Informe de TC de tórax

Descripción de hallazgos:
Tráquea y vía aérea principal permeable. Pulmones adecuadamente insuflados, con signos de enfisema paraseptal y centroacinar en ambos lobulos superiores. En ambos campos pulmonares se identifican nódulos pequeños, calcificados, de distribución aleatoria. Grandes vasos mediastínicos de configuración habitual. Nódulo hiliar derecha de 23 x 21 mm con densidad de partes blandas con estenosis del bronquio para el segmento medial del LID. Adenopatía hiliar derecha de 15 cm. Adenopatía subcarinal de 34 x 17 mm Linfonodos mediastínicos de hasta 19 mm de diámetro mayor. Aorta torácica de calibre normal.

Impresión:
Nódulo pulmonar derecho de aspecto neoplásico con estenosis total del bronquio para el segmento medial del LID. Adenopatías hiliar derecha y subcarinal. Enfisema pulmonar. Granulomas calcificados bilaterales.